TOMOGRAFÍA COMPUTADA DE TÓRAX

DESCRIPCIÓN DE HALLAZGOS:
Examen limitado por artefacto de movimiento. Tráquea y bronquios principales permeables. Imágenes de relleno alveolar y de vidrio esmerilado bilaterales. Imagen quística en el ápice pulmonar derecho. Mide 15 mm, inespecífico. Leve derrame pleural bilateral. Superficie pericárdica impresiona sin alteraciones. Corazón aumentado de tamaño a expensas de todas sus cámaras. Tronco de la arteria pulmonar prominente, mide 32 mm de calibre. El resto de los grandes vasos mediastínicos se observan permeables, de calibre normal. No se identifican lesiones óseas traumáticas ni destructivas.

IMPRESIÓN DIAGNÓSTICA:
Estudio extremadamente limitado dada la presencia de artefactos de movimiento, en estas condiciones no es posible descartar presencia de EPD. Opacidades de relleno alveolar inespecíficas. Pueden tener un congestivo. Leve dilatación del tronco arteria pulmonar que puede estar en el contexto de hipertensión pulmonar. Cardiomegalia a expensas de las cuatro cámaras cardíacas. Se acompaña de moderados cambios congestivos pulmonares. Quiste en ápice pulmonar derecho, inespecífico.